TOMOGRAFÍA COMPUTADA DE TÓRAX

DESCRIPCIÓN DE HALLAZGOS:
Nódulo de 2 mm en el lobulo superior derecho y nódulo en el plano de la cisura mayor a izquierda sin cambios con respecto a control previo. En el lóbulo inferior izquierdo han aparecido tres pequeñas imágenes nodulares no mayores de 3 mm de diámetro, no visibles en control previo. En ambos lóbulos inferiores y en el lóbulo medio se observan algunas zonas de atenuación en vidrio esmerilado de aspecto inespecifico. El árbol traqueo bronquial principal se observa permeable. No se observa linfonodos mediastínicos aumentados de tamaño. Las estructuras vasculares mediastínicas no presentan alteraciones significativas. Cámaras cardiacas de tamaño dentro de rangos normales. No se observa derrame pleural. No se observa derrame pericárdico. En la quinta y sexta costilla izquierda a aparecido focos de fractura hueso patológico, con callo óseo en formación. Las restantes lesiones escleróticas y líticas en cuerpos vertebrales y costillas no presentan variaciones. Catéter de quimioterapia con su extremo distal en vena cava superior.